Hallazgos:
Cambios cicatriciales post quirúrgicos en el lóbulo superior derecho. No se observan nódulos pulmonares ni focos de condensación. Tráquea y bronquios principales permeables. Grandes vasos de configuración y calibre normal. Corazón de tamaño normal. No se observan linfonodos hiliares o mediastínicos aumentados de tamaño. Esteatosis hepática difusa.

Impresión diagnóstica:
Cambios post quirúrgicos en el lóbulo superior derecho.